Hallazgos: Árbol tráqueo-bronquial principal permeable. Grandes vasos mediastínicos de trayecto y calibre normales. Pulmones bien insuflados, sin imágenes de condensación. Disminución de volumen del lóbulo superior izquierdo, asociado a opacidades reticulares, vidrio esmerilado y bronquiectasias por tracción en el segmento apicoposterior. Nódulos pulmonares derechos menores de 3 mm. No se observa derrame pleural. No se observa linfonodos mediastínicos aumentados de tamaño. Corazón de tamaño normal. Nódulo hipodenso tiroídeo derecho con pequeñas calcificaciones, de 9 mm.
Impresión diagnóstica: Cambios pulmonares post actínicos en el lóbulo superior izquierdo. Pequeños nódulos pulmonares derechos de naturaleza indeterminada. Nódulo tiroideo derecho.